Tomografía computada de tórax

Hallazgos:
Examen técnicamente adecuado, con buena opacificación de la arteria pulmonar y sus ramas. No se observan defectos de llene en el árbol arterial pulmonar compatibles con trombos. Tronco de la arteria pulmonar levemente aumentado de calibre, mide 33 mm de diámetro. Cámaras cardiacas de tamaño conservado, con relación VD/VI < 1. Signos de hipertrofia concéntrica del ventrículo izquierdo. Pericardio sin alteraciones. Grandes vasos mediastínicos sin alteraciones. Enfermedad ateromatosa de tres vasos. Stent en ADA. No se observan linfonodos mediastínicos mayores de 10 mm. No se observa derrame pleural. Árbol traqueo-bronquial principal permeable. Atelectasias bibasales subsegmentarias. No se identifican imágenes de condensación ni nódulos mayores de 6 mm. Esqueleto torácico sin lesiones traumáticas ni destructivas evidentes.

Impresión:
Examen sin evidencias de tromboembolismo pulmonar. Cardiomegalia con hipertrofia ventricular izquierda. Leve aumento del calibre del tronco de la arteria pulmonar. Enfermedad ateromatosa de tres vasos. Stent en ADA.